DESCRIPCIÓN DE HALLAZGOS:
Traquea y bronquios principales permeables. Campos pulmonares bien expandidos . No hay condensaciones. No hay signos de enfermedad de vía aérea pequeña. No se observa derrame pleural. Corazón de tamaño normal. No hay derrame pericardio . No hay tromboembolismo ni disección.

IMPRESIÓN:
Examen sin alteraciones evidentes.